INFORME DE TC DE TÓRAX

DESCRIPCIÓN DE HALLAZGOS:
Examen con buena opacificación de la arteria pulmonar y sus ramas. No se observan defectos de llene en el árbol arterial pulmonar compatibles con trombos. Tronco de la arteria pulmonar en rango normal-alto, mide 29 mm de diámetro. Tronco de la aorta ascendente mide 36 mm. Leve cardiomegalia, con relación VD/VI < 1. Grandes vasos mediastínicos sin alteraciones. No se observan linfonodos mediastínicos aumentados de tamaño. Derrame pleural leve bilateral. Pericardio sin alteraciones. Árbol traqueo-bronquial principal permeable. Engrosamiento del intersticio peribroncovascular asociado a patrón septal liso difuso y bilateral, de mayor representación hacia ambos lóbulos inferiores con engrosamiento de las cisuras. Nódulo de 5.5 mm en el segmento apical del LSD (S: 2/3 I:70/260), Nódulo de 6 mm en el segmento medial del lóbulo medio (S: 2/3 I:I30/260) En el segmento língular superior de identifica un nódulo de 6,5 mm (S: 2/3 I:119/260) y otros 2 nódulos de 5 mm adyacente a éste ((S: 2/3 I:121/260), también son visibles al menos 3 pequeños nódulos de 4 mm, inespecíficos. Esqueleto torácico sin lesiones traumáticas ni infiltrativas evidentes. Aumento leve del tamaño de la glándula tiroides, el cual puede caracterizarse de manera dirigida con estudio mediante ultrasonido.

IMPRESIÓN DIAGNÓSTICA:
Examen sin evidencias de tromboembolismo pulmonar. Los hallazgos descritos en el parénquima pulmonar son sugerentes de edema pulmonar. Leve cardiomegalia. Derrame pleural leve bilateral. Nódulos pulmonares bilaterales, se sugiere control.